Tomografía computada de tórax
Hallazgos: Árbol traqueo bronquial principal permeable. No se observan focos de condensación pulmonar. No hay signos de derrame pleural ni de neumotórax. No se observan nódulos pulmonares. Aorta y vena cava superior permeables. Corazón de tamaño normal. No se observan adenopatías mediastínicas.
Impresión: Examen sin hallazgos de diseminación intratorácica.